TC DE TÓRAX

HALLAZGOS:
Traqueo bronquial principal es permeable. No se observan imágenes de condensación ni nódulos sospechosos. Moderado enfisema centrolobulillar y paraseptal, sin cambios. Bandas lineales basales izquierdas, aspecto cicatricial. Placas calcificadas pleurales bilaterales, sin cambios. No se observa derrame pleural. Corazón de tamaño normal. Ateromatosis cálcica de arterias coronarias. Grandes vasos mediastínicos de trayecto y calibre normales. Ateromatosis cálcica de la aorta y troncos supraaórticos. No se observan adenopatías mediastínicas. Esqueleto torácico sin lesiones traumáticas ni destructivas.

IMPRESIÓN DIAGNÓSTICA:
Moderado enfisema pulmonar. Bandas cicatriciales basales izquierdas. Ateromatosis aortocoronaria.